Tomografía computada de tórax

Descripción de hallazgos:
Árbol tráqueo-bronquial principal permeable. Grandes vasos mediastínicos de trayecto y calibre normal. Pulmones moderadamente insuflados, sin imágenes de condensación ni nódulos, con algunas bandas atelectásicas basales derechas secundarias a ascenso del hemidiafragma ipsilateral. No se observa derrame pleural. No se observa linfonodos mediastínicos aumentados de tamaño. El tronco de la arteria pulmonar mide 24mm. Corazón de tamaño normal. Nódulos tiroídeos derechos sin cambios. Hernia hiatal.

Impresión diagnóstica:
Ascenso de hemidiafragma derecho. Hernia hiatal Bocio nodular